TOMOGRAFÍA COMPUTADA DE TÓRAX
HALLAZGOS: Árbol tráqueo-bronquial principal permeable. Secreciones en la traquea. Moderado enfisema centrolobulillar y paraseptal bilateral. Nódulo sólido de 10 mm en segmento anterior de lóbulo superior derecho. Nódulo de 20 mm en el lóbulo medio. Focos de condensación múltiples, periféricos, rodeados de un halo en vidrio esmerilado, ubicados en el lóbulo medio, segmento superior del lóbulo inferior derecho y lóbulo superior izquierdo. Leve derrame pleural bibasal. Aorta toráxica de trayecto y calibre normales. No se observan imágenes sugerentes de disección, trombo mural ni úlcera penetrante. Grandes vasos mediastínicos de trayecto y calibre normal. Moderada ateromatosis parietal cálcica de arco aórtico, troncos supra-aórticos y aorta descendente. Se logra adecuado contraste a nivel de arteria pulmonar y ramas segmentarias. No se observan defectos de llene sugerentes de trombos. Arteria pulmonar a nivel de la bifurcación mide 34 mm. Corazón aumentado de tamaño, sin desviación de septo y con relación VD/VI menor a 1. No se observa linfonodos mediastínicos aumentados de tamaño. Adenopatías hiliares y mediastínicas calcificadas. Alambres de esternotomía indemnes. En cortes abdominales se observa imágen de aspecto quístico, lobulada, de paredes engrosadas, que mide aproximadamente 12cm de diámetro, ubicada en el bazo
IMPRESIÓN: Condensaciones multiples rodeadas de halo en vidrio esmerilado que dentro de los diagnósticos diferenciales se debe considerar focos de hemorragia alveolar. Nódulos pulmonares derechos de naturaleza indeterminada, posiblemente inflamatorios. Moderado enfisema pulmonar bilateral. Cardiomegalia. Signos de hipertensión pulmonar. Leve derrame pleural bilateral. Imagen quística compleja del bazo. Moderada ateromatosis parietal cálcica de troncos supra-aórticos y aorta toráxica.